TC de tórax

Descripción de hallazgos:
Se obtiene contraste adecuado de la arteria pulmonar y sus ramas hasta nivel segmentario. Artefactos de movimiento en ramas segmentarias de los lóbulos inferiores, lo que impide su valoración. Se observa resolución de las imágenes de trombo visibles en tomografía computada previa, persistiendo solo un fino defecto lineal en la rama interlobar derecha. Tronco de la arteria pulmonar de calibre normal. Cámaras cardíacas derechas de tamaño normal. Pericardio fino. No se observa foco de condensación. Vía aérea central permeable.

Impresión:
Pequeño defecto lineal residual en arteria interlobar derecha.